TC de tórax

Descripción de hallazgos:
En el parénquima pulmonar persisten los numerosos nódulos subpleurales menores a 1 cm que predominan en ambos lóbulos superiores y no han variado significativamente. Nódulo de 6 mm en el segmento medial del lóbulo medio, el cual no ha variado respecto a examen previo. No se observa nuevos nódulos. No se observan lesiones óseas. Aorta y arteria pulmonar de calibre normal. Corazón de tamaño normal. No hay alteraciones pericárdicas. No se demostró adenopatías mediastínicas.

Impresión:
Control de Ca de colon, múltiples nódulos pulmonares de predominio subpleural, todos menores de 1 cm que no han variado significativamente respecto a controles previos disponibles.